Tomografía computada de tórax
Descripción de hallazgos: Árbol traqueobronquial principal permeable. No se observan imágenes de condensación. Nódulos de 4 y 3 mm en el lóbulo inferior derecho (imagen 208, 222). Nódulo de 4 mm en lóbulo inferior izquierdo (imagen 214). Nódulo sólido en el segmento lateral del lóbulo medio, 5 mm y aspecto poligonal (Imagen 151). Superficies pleurales y pericardio sin alteraciones. Corazón de tamaño normal. Calcificación coronaria proyectada al tercio medio de la DA. Grandes vasos mediastínicos de calibre y trayecto normales. No se observan linfonodos mediastínicos ni hiliares aumentados de tamaño. Acuñamiento anterior del cuerpo vertebral de T7 y T8. Espondilosis dorsal. Pequeña hernia hiatal por deslizamiento. El imagen de abdomen superior destaca severa disminución de la densidad del hígado. Incidentalmente se observa acentuado reemplazo adiposo del músculo subescapular derecho.
Impresión: Nódulos pulmonares de naturaleza indeterminada. Acuñamiento flexo compresivo de T7 y T8. Ateromatosis cálcica coronaria. Acentuada esteatosis hepática. Atrofia del subescapular derecho.